Informe de TC de tórax
Hallazgos: Árbol tráqueo-bronquial principal permeable, con tubo traqueal con su extremo distal a 48 mm de la carina. Aumento de las atelectasias pasivas de los segmentos basales de ambos lóbulos inferiores, en relación a leve aumento del derrame pleural bilateral. Enfisema centrolobulillar aislado. Pericardio sin alteraciones. Corazón de tamaño normal. Ateromatosis calcificada de arterias coronarias, arco aórtico y nacimiento de carótida común izquierda. Catéter venoso yugular derecho, con extremo distal en aurícula ipsilateral. Linfonodos mediastínicos paratraqueales inferiores izquierdas y subcarinales levemente aumentados de tamaño, sin cambios respecto a examen previo. Sonda enteral enhebrando el esófago con extremo distal intragástrico. Cambios degenerativos de columna dorsal.
Impresión: Leve derrame pleural bilateral, de mayor cuantía respecto de examen previo, asociado a atelectasias bibasales.